TC de tórax
Hallazgos: Árbol tráqueo-bronquial principal permeable. Enfisema paraseptal y centrolobulillar en ambos pulmones, distribuidos predominantemente en los lóbulos superiores. Densidades lineales irregulares de aspecto residual en el vértice de ambos lóbulos superiores. Persisten nódulos de 3,6 mm en segmento basal posterior y de 2 mm en el segmento basal anterior y lateral del lóbulo inferior derecho. Granulomas calcificados de 2 mm en los segmentos basales posteriores de ambos lóbulos inferiores. Persiste engrosamiento focal de 6 mm de diámetro en el plano de la cisura mayor izquierda a la altura del bronquio lingular. Derrame pleural moderado a derecha asociado a atelectasia pasiva de lóbulo inferior derecho. Abundantes placas de ateromatosis calcificadas en las paredes aórticas. Corazón de tamaño normal. Calcificaciones en el plano de la válvula aórtica. Calcificaciones en arterias coronarias.
Impresión diagnóstica: Control de nódulos pulmonares, estables. Derrame pleural derecho moderado. Enfisema pulmonar moderado, sin variaciones significativas. Ateromatosis cálcica aórtica y coronaria.